Tomografía computada de tórax

Hallazgos:
Árbol traqueo-bronquial principal permeable. Bronquiectasias bilaterales, algunas de morfología varicosa, mayores en el lóbulo superior derecho, segmento medial del lóbulo medio, segmento basal posterior del lóbulo inferior derecho y en segmento anterior del lóbulo superior izquierdo. Persiste la imagen atelectásica de los segmentos basales del lóbulo inferior derecho, de morfología redondeada, con pequeña calcificación puntiforme en su espesor y que impresiona realzar en forma homogénea, la cual no varía significativamente. Bandas parenquimatosas bilaterales, más abundantes en base pulmonar izquierda, lóbulo medio y língula. Derrame pleural leve a derecha con burbujas de gas en su espesor, asociado a realce y engrosamiento liso de las hojas pleurales. Mínimo derrame laminar izquierdo, que también muestra engrosamiento liso pleural. No identifico engrosamientos nodulares pleurales categóricos. No se observa derrame pericárdico. Corazón de tamaño normal. Calcificaciones coronarias. Grandes vasos mediastínicos de trayecto y calibre normales. Placas de ateroma hipodensas en el arco aórtico y aorta descendente. Persisten las adenopatías paracardíacas derechas de hasta 8 mm y en cadena mamaria interna derecha de hasta 5 mm, que no han variado significativamente en tamaño. Aumento de tamaño de dos pequeñas adenopatías prevasculares, que miden hasta 7 mm. Aumento de atenuación del tejido adiposo en mediastino anterior, no definiéndose masas propiamente tales ni neumomediastino. Esqueleto torácico sin lesiones agresivas evidentes.

Impresión:
Derrame pleural leve derechu, con características de exudado. Derrame pleural laminar izquierdo. Imagen atelectásica de morfología redonda de los segmentos basales del lóbulo inferior derecho.. Bronquiectasias bilaterales. Adenopatías mediastínicas y cambios inflamatorios en mediastino anterior. Ateromatosis aortocoronaria.